INFORME DE TC DE TÓRAX
DESCRIPCIÓN DE HALLAZGOS: Examen limitado por artefacto producido por material de osteosíntesis en columna dorsolumbar. Se alcanza adecuado contraste de arteria pulmonar y ramas principales. No se observa defectos de llene sugerentes de trombos. El tronco de la arteria pulmonar es de calibre normal, mide aproximadamente 25 mm. Corazón de tamaño conservado, con una relación VD-VI menor de 1. Aorta torácica de calibre normal. Linfonodos mediastínicos de tamaño conservado. Vía aérea principal permeable. No se observa focos de condensación. Fenómenos atelectásicos en los lóbulos inferiores. No se observa derrame pleural ni neumotórax. Material de osteosíntesis en columna dorsolumbar.
IMPRESIÓN: Examen sin evidencias de tromboembolismo pulmonar en las condiciones descritas.